Hallazgos:
Traquea y bronquios principales permeables y de calibre normal. En el parénquima pulmonar no se observan nódulos ni signos de compromiso intersticial. Pequeñas bandas lineales de aspecto atelectásico basal bilateral. No se observa derrame pleural. Grandes vasos de configuración y calibre conservado. Ateromatosis aórtica. No se observa linfonodos hiliares o mediastínicos aumentados de tamaño. Pérdida de definición de cortical posterior del cuerpo de T2 asociado a una imagen lítica de 6 mm. de diámetro que se sugiere evaluar con Cintigrama. Engrosamiento de la piel nódulo mamario derecho asociado a un linfonodo axilar aumentado de tamaño (1,7 cm.).

Impresión:
Ca. de mama derecha. Examen sin hallazgos sugerentes de diseminación secundaria intratorácica. Ateromatosis aórtica. Pequeña imagen lítica en T2 que se sugiere evaluar con Cintigrama.